Tomografía computada de tórax
Hallazgos: Ha disminuido significativamente la colección que se encontraba en relación al ascenso gástrico, en correspondencia con la presencia de un tubo de drenaje a este nivel. Ha disminuido también el derrame pleural derecho loculado en la región superior e inferior. El drenaje inferior se encuentra introducido aproximadamente 6 cm en el tórax. Persiste un lóculo que se ubica a la altura de la cisura menor. No se observan alteraciones significativas en el parénquima pulmonar, excepto por las condensaciones de aspecto atelectásico visibles también en examen previo. Tubo traqueal bien situado.
Impresión diagnóstica: Control Ca esófago operado.